TOMOGRAFÍA COMPUTADA DE TÓRAX
HALLAZGOS: Arbol traqueobronquial principal permeable. No se observan focos de condensación. Algunas imágenes aisladas de enfisema centrolobulillar, Nódulo calcificado de 4 mm en el mismo segmento ántero-medial del lóbulo inferior izquierdo. No se observa derrame pleural ni neumotórax. Linfonodos mediastínicos de morfología y tamaño normal. Corazón de tamaño normal. No se observa derrame pericárdico. Grandes vasos mediastínicos de calibre conservado.
IMPRESIÓN: Nódulo calcificado pulmonar izquierdo, de aspecto benigno.